TC de tórax

Hallazgos:
Árbol tráqueo-bronquial principal permeable. Grandes vasos mediastínicos de trayecto y calibre normal. Calcificaciones parietales aorticas. Corazón de tamaño normal. Pulmones bien insuflados, sin sombras de condensación. Nódulo de 3 mm de diámetro en el segmento superior del lobulo inferior derecho. Nódulo de 2 mm en el segmento basal anterior del lobulo inferior derecho. Dos nódulos en el segmento basal posterior del lobulo inferior derecho de 4 y 2 mm de diámetro. Nódulo de 3 mm en el segmento lingular superior. Nódulo calcificado de 2 mm de diámetro en el segmento basal anteromedial del lobulo inferior izquierdo. Nódulo calcificado de 4 mm de diámetro en el segmento lingular inferior. No se observa derrame pleural. No se observa linfonodos mediastínicos aumentados de tamaño.

Impresión:
Nódulos pulmonares calcificados de aspecto benigno. Nódulos pulmonares no calcificados de naturaleza indeterminada.